TC de tórax
Hallazgos: Árbol tráqueo-bronquial principal permeable. Grandes vasos mediastínicos de trayecto. Aumento de calibre de la arteria pulmonar que mide 33 mm a nivel de la bifurcación. Pulmones bien insuflados. Masa pulmonar en segmento posterior del lóbulo inferior derecho de 40 x 20 mm, sin cambios significativos en morfología ni tamaño, respecto a control previo El nódulo del segmento superior del LID ha disminuido significativamente persistiendo solo tenue opacidad en vidrio esmerilado en su ubicación. No se observa derrame pleural. No se observa linfonodos mediastínicos aumentados de tamaño. Corazón de tamaño normal. Lesiones óseas blásticas costales, esternales y de cuerpos vertebrales sin variaciones. Catéter de quimioterapia con extremo en vena cava superior. IMPRESIO DIAGNÓSTICA: Masa pulmonar sin cambios respecto a examen previo. Reducción significativa del nódulo pulmonar en segmento superior LID Resto sin variaciones significativas.